TOMOGRAFÍA COMPUTADA DE TÓRAX
HALLAZGOS: Árbol traqueobronquial principal permeable. No se observan focos de condensación. Pequeñas imágenes de impactación mucosa de la vía aérea distal en lóbulo inferior izquierdo. Pequeñas opacidades nodulares en vidrio esmerilado, el mayor de hasta 7 mm (p.ej. imagen 182 en segmento basal lateral del lóbulo inferior derecho) y otros nódulos sólidos puntiformes, algunos de estos marginados por vidrio esmerilado. Nódulo pericisural derecho en cisura menor, con aspecto de linfonodo intrapulmonar. Corazón de tamaño normal. Fina calcificación en el plano valvular aórtico. Pericardio fino, sin derrame. No se observa derrame pleural. Grandes vasos mediastínicos de calibre está conservado. Pequeñas placas cálcicas en origen de la subclavia izquierda y en aorta descendente. Linfonodos mediastínicos de tamaño normal. Lesión mixta predominantemente esclerótica con un foco con densidad adiposa, de bordes definidos, sin destrucción de la cortical ni asociada a masa de partes blandas, ubicada en el sexto arco costal derecho. Leve ginecomastia izquierda.
IMPRESIÓN DIAGNÓSTICA: Nódulos pulmonares sólidos y subsólidos bilaterales, que pudieran ser de origen inflamatorio infeccioso. Leve ateromatosis aórtica. Lesión mixta en arco costal derecho de aspecto no agresivo. Entre los diagnósticos diferenciales considerar lipoma esclerosante y displasia fibrosa.